Tomografía computada de tórax

Hallazgos:
Aorta ascendente y descendente de similares características respecto a estudio previo. El hematoma intramural del segmento proximal de aorta ascendente se mantiene de similar espesor, sin signos de resangrado, rotura ni extravasación del medio de contraste. Persiste sin cambios pequeño paso de contraste desde lumen al hematoma mural ubicado a 62 mm caudal a la carina. Ha desaparecido el pseudoaneurisma de rama intercostal. Troncos supra-aorticos permeables. Bypass carótido - subclavio izquierdo permeable, con discretos cambios de atenuación adyacentes a su trayecto en contexto post-quirúrgico reciente. No se evidencia filtraciones. Resto de grandes vasos mediastínicos sin variación. Corazón de tamaño normal. Pericardio sin alteraciones. Leve derrame pleural izquierdo y laminar a derecha. Árbol traqueo-bronquial principal permeable. Condensación y atelectasia de segmentos basales del LII asociadas a ascenso diafragmático ipsilateral. Resto sin cambios significativos.

Impresión diagnóstica:
Control de hematoma intramural de aorta descendente y disección aortica tipo B sin evidencias actuales de resangrado o rotura.